DESCRIPCIÓN DE HALLAZGOS: Árbol traqueo-bronquial principal permeable. Pulmones sin imágenes de condensación. Nódulo de 3 mm en segmento anterior del lóbulo superior derecho ( imagen 136), sin cambios. No han aparecido nuevos nódulos. Superficies pleurales y pericardio sin alteraciones. Corazón de tamaño normal. Pequeña placa calcificada coronaria. Grandes vasos mediastínicos de trayecto y calibre normales. Adenopatías periesofágicas de 18 x 20 mm (antes 20 x 22 mm). Otros pequeños linfonodos periesofágicos de 8 y 5 mm, sin cambios. Adenopatías cervicales inferiores bilaterales de hasta 21 mm y 13 mm a derecha, sin cambios significativos. Esófago de pared engrosada con contenido líquido. Esqueleto torácico sin lesiones infiltrativas. Reservorio de quimioterapia la región pectoral izquierda con extremo distal en aurícula derecha.
IMPRESIÓN: Adenopatías cervicales inferiores bilaterales y periesofágicas, sin cambios significativos.